Hallazgos: Árbol traqueo-bronquial principal permeable. Persisten las bronquiectasias cilíndricas pequeñas en lóbulo medio, língula y lóbulo inferior izquierdo, algunas con impactación mucosa bronquial. No se observa focos de condensación ni neumotórax. Persisten las bandas densas en el segmento lateral del lóbulo medio y língula y las densidades lineales irregulares periféricas bilaterales, algunas de ellas asociadas a osificaciones dendritiformes, sin cambios. Atelectasia parcial de la língula similar a estudio previo. Persiste el nódulo sólido de 7 mm en el segmento lateral del lóbulo medio, sin cambios desde 2014 (imagen 190). No han aparecido nuevos nódulos. Superficies pleurales y pericardio sin alteraciones. Corazón de tamaño normal. Grandes vasos mediastínicos de trayecto y calibre normales. Ateromatosis aórtica y vasos supraaórticos. No se observan linfonodos mediastínicos aumentados de tamaño. Esqueleto torácico sin lesiones traumáticas ni infiltrativas evidentes. Cambios degenerativos a nivel de columna dorsal. Pequeña hernia de Bochdalek derecha. Hernia hiatal por deslizamiento. Calcificación mamaria izquierda.
Impresión: Nódulo pulmonar derecho sin cambios en 5 años, de comportamiento benigno. Bronquiectasias bilaterales. Hernia hiatal. Resto sin cambios significativos.